Descripción de hallazgos:
Tráquea y bronquios principales permeables. En el segmento basal lateral del lóbulo inferior derecho se encuentra un nódulo sólido bien delimitado de 16 mm, no calcificado. Atelectasia basal derecha. No observo otros nódulos ni masas pulmonares. No observo adenopatías mediastínicas. Aorta y arteria pulmonar de calibre y trayecto normal. Corazón de tamaño normal. El cuerpo vertebral D11 presenta una extensa lesión osteolítica con un voluminoso componente con densidad de partes blandas, con extensión intrarraquidea. Nódulo con realce y densidad de tejidos blandos en la región paravertebral posterior izquierda de 2 cm a nivel de D12. Pequeño nódulo de 3 mm subpleural en el segmento basal lateral del lóbulo inferior derecho.

Impresión:
Nódulo del lóbulo inferior derecho de aspecto sospechoso de malignidad (puede corresponder a implante secundario o lesión primaria). Lesión lítica vertebral dorsal , nódulo paravertebral izquierdo.